Hallazgos: Examen limitado por adquisición en espiración. Árbol traqueobronquial principal permeable. Engrosamiento difuso de las paredes bronquiales. Stent de vena cava superior desde el segmento caudal de la vena yugular interna derecha, el cual se encuentra ocupado en toda su extensión por una imagen hipodensa endoluminal, compatible con trombo, descrito en exámenes previos. No hay representación de la vena yugular interna izquierda; trayecto filiforme del tronco venoso braquicefálico izquierdo y del segmento cefálico de la vena subclavia izquierda, compatible con trombosis crónica. Importante circulación colateral venosa bilateral en mediastino de pared torácica. Origen común de la arteria carótida interna derecha y del tronco arterial braquicefalico, como variante anatómica Corazón de tamaño conservado. Extensa ateromatosis de arterias coronarias. No se observa derrame pericárdico. Atelectasias bibasales, mayor a izquierda. Leve enfisema pulmonar centrolobulillar. Ha aparecido leve derrame pleural bilateral. No se observa adenopatías mediastínicas. Esqueleto torácico sin lesiones infiltrativas. Secuelas de fracturas costales bilaterales.
Impresión: Aparición de leve derrame pleural bilateral. Atelectasias bibasales. Resto del estudio sin variaciones significativas.